HALLAZGOS: Examen técnicamente adecuado, con buena opacificación de la arteria pulmonar y sus ramas. No se observan imagenes categoricas que sugieran tromboembolismo pulmonar. Tronco de la arteria pulmonar de 33 mm de diámetro. Cámaras cardiacas de tamaño conservado, con relación VD/VI < 1. Grandes vasos mediastínicos tortuosos, con placas calcificadas parietales aórticas. No se observan linfonodos mediastínicos aumentados de tamaño. Superficies pleurales y pericardio sin alteraciones. Árbol traqueo-bronquial principal permeable. Pulmones hipoinsuflados, con artefacto de movimiento que dificulta la interperetación de los hallazgos parenquimatosos. No se identifican imágenes de condensación. Nódulo sólido poligonal subpleural del segmento superior del lóbulo inferior derecho. Esqueleto torácico sin lesiones traumáticas ni infiltrativas evidentes.
IMPRESIÓN: Examen sin evidencias categoricas que sugieran TEP. Aumento de calibre de la arteria pulmonar que puede estar en contexto de hipertensión pulmonar. Ateromatosis aórtica. Nódulo sólido del lóbulo inferior derecho, de naturaleza indeterminada, posiblemente corresponda a un linfonodo.